TC DE TÓRAX
HALLAZGOS: Volúmenes pulmonares conservados. Se evidencia un patrón reticular con áreas de panalización en forma bilateral, de predominio periférico que presenta una discreta preferencia por lóbulos inferiores, pero que respeta senos costrofénicos. Enfisema paraseptal Arbol traqueobronquial de aspecto conservado. No se observan linfoadenopatías. Cámaras cardiacas de aspecto normal.
IMPRESIÓN: Hallazgos compatibles con fibrosis sin patron claro de UIP /addendum 9/5/2011 Addendum escrito por: Addendum: Se compara con tomografia computada previa del 13.04.2011. No se observa variaciones significativas en el compromiso pulmonar caracterizado por zonas parchadas de fibrosis cortical , con respeto relativo de los senos costofrenicos posteriores. IR: enfermedad pulmonar difusa con fibrosis cortical, sin patrón clásico de UIP.